Descripción de hallazgos: Examen técnicamente adecuado, buena opacificación de las arterias pulmonares y sus ramas. No se observan defectos de llene en el territorio pulmonar compatibles con trombos. Pericardio sin alteraciones. Cámaras cardiacas de tamaño conservado, con relación de V1 menor a 1. Grandes vasos mediastínicos de trayecto y calibre normales, permeables. Ateromatosis calcificada de aorta y supraaórticas. No se observan linfonodos mediastínicos aumentados de tamaño. No se observa derrame pleural. Arbol traqueo bronquial principal permeable. Atelectasia cicatrizal subtotal del lóbulo medio. Nódulo calcificado en el segmento posterior del lóbulo superior derecho. Nodulos sólidos en los segmentos basal posterior del lóbulo inferior derecho, en los segmentos superior y postero basal del lóbulo inferior izquierdo, el mayor de 3 mm, de aspecto indeterminados. No se observan imágenes de condensación. Dilatación esofágica difusa.
Impresión: Examen sin evidencias de tromboembolismo pulmonar. Atelectasia de LM. Nódulos pulmonares de aspecto indeterminado. Dilatación de esófago, sugiere trastorno motor.